Descripción de hallazgos: Tráquea y bronquios de calibre normal, permeables. Nódulos pulmonares en segmentos superior y en segmentos basales de ambos lóbulos inferiores, mayor a derecha los que miden hasta 6 mm el mayor siendo previamente de hasta 4 mm. Se observa a demás incremento de tamaño de nódulo del lóbulo medio que mide 3 mm en la actualidad siendo previamente de 2 mm. Superficies pleurales normales. Corazón de tamaño normal. Arteria pulmonar de calibre conservado. Aorta de calibre y trayecto normales. Vena cava superior y tronco vasculares supraaórticos de calibre normales. No se identifican adenopatías en mediastino. Catéter de quimioterapia con extremo distal en vena cava superior. Pared torácica sin lesiones. No se han agregado lesiones óseas destructivas. Persiste lesión radiolúcida no agresiva cuerpo vertebral de T7, sin cambios
Impresión diagnóstica: Control Ca de ampolla de Vater. Leve incremento de tamaño de nódulos pulmonares bilaterales respecto del control previo. Resto del examen sin variaciones significativas respecto del control previo del 26 de junio del 2018.